Tomografía computada de tórax

Descripción de hallazgos:
Árbol traqueo-bronquial principal permeable. Pulmones adecuadamente insuflados, sin imágenes de condensación. Nódulos poligonales, uno en la cisura mayor derecha de 6mm y dos en cisura izquierda de 5mm cada uno. No se observan nódulos pulmonares mayores de 4 mm. No se observa derrame pleural. Superficies pleurales y pericardio sin alteraciones. Corazón de tamaño normal. Grandes vasos mediastínicos de trayecto y calibre normales. No se observan linfonodos mediastínicos aumentados de tamaño. Esqueleto torácico sin lesiones traumáticas ni infiltrativas evidentes. En arco posterior de T9, se identifica área de esclerosis de 7mm, que impresiona como foco de enostosis. Pequeñas hernias de Bochdalek bilaterales con contenido adiposo.

Impresión:
Sin evidencia de diseminación secundaria intratorácica. Nódulos cisurales bilaterales que impresionan corresponder a linfonodos intrapulmonares.